Hallazgos:
Tráquea y bronquios principales permeables. Extenso derrame pleural bilateral, con condensación prácticamente global de ambos lóbulos inferiores, posiblemente por atelectasia pasiva. Tenues opacidades en vidrio esmerilado parcheadas en ambos campos pulmonares, asociadas a septos interlobulillares engrosados, lo que puede indicar edema pulmonar cardiogénico. Tronco de la arteria pulmonar dilatado (34 mm). Cardiomegalia moderada. Calcificaciones en arterias coronarias. Sonda transesofágica avanzada hasta abdomen.